Descripción de hallazgos:
Árbol traqueo bronquial principal permeable. Opacidades focales en vidrio esmerilado en ambos pulmones, con desaparición de las previas y aparición de otras en nuevos segmentos. Lesiones de aspecto cicatricial en el lóbulo superior izquierdo, sin cambios. Corazón de tamaño normal. No se identifican adenopatías mediastínicas. Discretos engrosamientos pleurales inespecíficos, con algunas calcificaciones a derecha.

Impresión diagnóstica:
Focos pulmonares migratorios. Considerar neumonía organizada en evolución ¿toxicidad a drogas?.